Tomografía computada de tórax

Hallazgos:
Árbol traqueo-bronquial principal permeable. Nódulos pulmonares derechos calcificados sin cambios (imagen 66 y 126). No han aparecido nuevos nódulos. Engrosamientos pleurales bilaterales, secundarios a pleurodesis, sin cambios. Corazón de tamaño normal. Pericardio sin alteraciones. Grandes vasos hiliares y mediastínicos de trayecto y calibre conservado. Ateromatosis calcificada aortocoronaria y de troncos supraaórticos, estenosis crítica del origen de la arteria subclavia derecha. Han disminuido de tamaño los linfonodos mediastínicos prevasculares y retrotraqueal, el de mayor tamaño actualmente mide 6 mm. Algunos linfonodos subcarinales de hasta Las adenopatías axilares izquierdas y retrocrural derecha de menor tamaño que en estudio previo, la de mayor tamaño axilar izquierda mide 12 mm. Esqueleto torácico sin evidencias de lesiones infiltrativas. Espondilosis dorsal. Tornillo de osteosíntesis en cabeza humeral derecha. Catéter con extremo distal en vena braquiocefálica izquierda.

Impresión:
Disminución de tamaño de las adenopatías mediastínicas y axilares respecto a estudio previo. Ateromatosis aórtica y coronaria, estenosis crítica del origen de arteria subclavia derecha. Resto del examen sin cambios significativos.